Informe de TC de tórax

Hallazgos:
Extensas calcificaciones del plano valvular aórtico. Aorta torácica de calibre y trayecto conservados. Extenso compromiso ateromatoso hipodenso difuso y circunferencial, con calcificaciones marginales, con extensión a troncos supraaórticos. No se observan calcificaciones en la porción ascendente. No se observa imágenes parietales hiperdensas ni flap de disección. Como variante anatómica, se observa que la arteria vertebral izquierda se origina en el arco aórtico. Arterias renales permeables. A nivel de la aorta infrarrenal, se observa una dilatación aneurismática de hasta 28 mm de diámetro y 44 mm de longitud aproximada, asociada a moderada ateromatosis, hipodensa, irregular, que determina reducción del lumen vascular menor al 50%. Medidas de la aorta: Segmento Medida (mm) Anillo valvular aórtico 26 Porción sinusal 36 Unión sino-tubular 31 Aorta ascendente proximal 34 Aorta ascendente distal 31 Arco aórtico transverso 23 Arco aórtico distal 23 Istmo 22 Aorta descendente 24 Aorta infradiafragmática 23 Aorta a la altura del tronco celíaco 23 Aorta a la altura de la arteria mesentérica superior 20 Aorta a la altura de las arterias renales 18 Aorta infrarrenal 28 Tronco de la arteria pulmonar de 21 mm de diámetro. Moderado aumento de grosor de las paredes del VI. Ateromatosis coronaria. Pericardio sin alteraciones. Linfonodos mediastínicos de tamaño normal. Superficies pleurales sin alteraciones. Árbol traqueo-bronquial principal permeable. Pulmones adecuadamente insuflados, sin imágenes de condensación ni nódulos mayores a 4 mm. Escaso enfisema paraseptal bilateral, de predominio en ápices. Atelectasias subsegmentarias en lóbulos inferiores. Esqueleto torácico sin lesiones traumáticas ni destructivas. Cicatriz renal derecha, con calcificaciones de aspecto residual de hasta 6 mm.. Leve a moderada hidronefrosis derecha, de causa no evidente, que estaba presente en estudios anteriores. Quistes renales bilaterales de aspecto simple.

Impresión:
Signos de valvulopatía aórtica. Hipertrofia ventricular izquierda. Extensa enfermedad ateromatosa aórtica difusa. Ateromatosis coronaria. Leve enfisema pulmonar. Dilatación aneurismática de la aorta infrarrenal. Cicatriz renal derecha. Leve a moderada hidronefrosis derecha, de causa no evidente. Quistes renales bilaterales de aspecto simple, tipo Bosniak I.